TOMOGRAFÍA COMPUTADA DE TÓRAX

HALLAZGOS:
Pulmones hipoinsuflados. Derrame pleural laminar bilateral. Foco de condensación periférico en segmentos basales de ambos lóbulos inferiores. Arbol tráqueo bronquial principal permeable. No se observa linfonodos mediastínicos mayores de 10 mm. de diámetro en el eje menor. Cámaras cardíacas de tamaño dentro de rangos normales. Interposición de colon por delante de hígado (síndrome de Chilaiditis).